Descripción de hallazgos: Tráquea y bronquios permeables, de calibre normal. Tenue imagen de enfisema pulmonar. Nódulo de 6 mm en el segmento posterior del lóbulo superior derecho. Opacidades nodulares en el lóbulo inferior izquierdo, la mejor definida de 6 mm, ubicada en el segmento basal lateral. No se observa derrame pleural. Grandes vasos de trayecto y calibre conservado. Ateroesclerosis aórtica. Linfonodos hiliares y mediastínicos de tamaño normal.
Impresión: Nódulos pulmonares de naturaleza indeterminada. Enfisema pulmonar.